Descripción de hallazgos:
Árbol tráqueo bronquial principal permeable. Impactación mucosa en bronquio del lóbulo inferior izquierdo. No se observa foco de condensación. Bandas atelectásicas basales izquierdas. Los nódulos pulmonares descritos en exámenes previos presentan forma y tamaño similar, sin cambios. No han aparecido nuevos nódulos de carácter sospechoso. Superficies pleurales y pericardio sin alteraciones. Grandes vasos mediastínicos de calibre y trayecto conservados. No se observa linfonodos mediastínicos aumentados de tamaño. Esqueleto sin lesiones destructivas evidentes. Pequeña hernia hiatal por deslizamiento. Resto del estudio sin cambios respecto a previos.

Impresión:
Examen sin evidencias de compromiso secundario.